Informe de TC de tórax
Hallazgos: En el territorio vascular pulmonar no se observan defectos de llene que sugieran tromboembolismo. El tronco de la arteria pulmonar mide 33 mm. Corazón de tamaño normal. La relación VD - VI es menor de 1. Aorta torácica de trayecto y calibre conservado. Tráquea y bronquios permeables, de calibre conservado. Patrón micronodular bilateral de predominio en la regiones medias y superiores de ambos pulmones, simétrico, con distribución perilinfáticas. Se asocia a aumento atenuación en vidrio esmerilado en esta misma zonas y escasos focos de relleno alveolar. Adenopatías hiliares bilaterales, relativamente simétricas, paratraqueales y paraaórticas de hasta 13 mm. No se observan adenopatías cervicales o axilares. Nódulo tiroideo izquierdo de 9 mm. El resto de la glándula de estructura heterogénea. Nódulo en mama derecha, sin cambios al comparar con estudio previo.
Impresión: Examen sin hallazgos sugerentes tromboembolismo pulmonar o sobrecarga ventricular derecha. Aumento calibre del tronco de la arteria pulmonar. Aparición de un patrón micronodular bilateral asociado adenopatías mediastínicas e hiliares, que plantea el diagnóstico diferencial entre una enfermedad linfoproliferativa y granulomatosa (sarcoidosis). Se sugiere considerar estudio histológico.